TC DE TÓRAX

DESCRIPCIÓN DE HALLAZGOS:
Se compara con TAC previo del 24.11.2010. Los drenajes pleurales derechos no han cambiado de posición, uno en el seno costofrenico posterior y el otro en el vértice del hemitórax. El hidroneumotórax tabicado en la base derecha no ha variado. Persiste la falta de expansión del lóbulo inferior derecho probablemente por el engrosamiento de la pleura visceral. Las opacidades sugerentes de focos neumónicos en el lóbulo superior derecho prácticamente han desaparecido. El árbol traqueo bronquial principal se observa permeable. Las estructuras vasculares y mediastínicas no presentan alteraciones. Línea venosa en vena cava superior. Cámaras cardiacas de tamaño normal.

IMPRESIÓN DIAGNÓSTICA:
Hidroneumotórax tabicado a derecha sin variaciones. Engrosamiento de la pleura visceral del lóbulo inferior derecho con falta de reexpansión de este.